Informe de TC de tórax

Hallazgos:
Vía aérea principal permeable. Leve engrosamiento de las paredes bronquiales y algunas dilataciones en bronquiales cilíndricas en las bases. No se observa focos de condensación ni nódulos pulmonares sospechosos. Leve engrosamiento septal periférico en segmento lateral del lóbulo medio y en menor medida la língula, inespecífico. Pequeños nódulos calcificados en el lóbulo superior izquierdo, benignos. No se observa derrame pleural. Placa pleural calcificada en el segmento basal lateral del lóbulo inferior izquierdo. Grandes vasos mediastínicos permeables, de calibre conservado. Placas de ateroma parcialmente calcificadas parietales aórticas, en la aorta descendente hipodensas y de superficie ulcerada. Leve dilatación de las ramas pulmonares principales derecha e izquierda. Corazón de tamaño levemente aumentado, por leve dilatación de cámaras izquierdas. Calcificaciones coronarias. No se observa derrame pericárdico. No se observa adenopatías. Algunos linfonodos mediastínicos calcificados. Reservorio de quimioterapia en región pectoral derecha, con extremo distal de catéter en vena cava superior. No se observa lesiones óseas destructivas. Secuela de fractura del sexto arco costal anterior derecho.

Impresión diagnóstica:
Sin evidencias de diseminación secundaria. Cardiomegalia leve. Ateromatosis aortocoronaria, con placas de aspecto vulnerable en aorta descendente. Placa pleural calcificada basal izquierda.